TC de tórax

Hallazgos:
Artefacto de movimiento respiratorio. Adecuado contraste de arteria pulmonar y de ramas principales. Dilatación y defectos de llene centrales en ramas arteriales para los segmentos basal anterior y basal posterior del lóbulo inferior derecho, lingular superior, basal lateral y basal anteromedial del lóbulo inferior izquierdo compatible con trombos, con extensión hacia ramas subsegmentarias. Tronco de la arteria pulmonar de calibre conservado. Cámaras cardíacas de tamaño normal, con una relación VD-VI menor a uno. Aorta torácica permeable y de calibre conservado. Existe progresión significativa del compromiso pulmonar derecho, con aumento de tamaño y número de las condensaciones y masas pulmonares y aumento de los elementos intersticiales de ese lado, así como su extensión al hilio y mediastino. Persiste la opacidad focal en vidrio esmerilado en el segmento anterior del lóbulo superior izquierdo. También hay aumento de número y tamaño de las adenopatías mediastínicas e hiliares bilaterales, las que actualmente presentan centro hipodenso, de aspecto necrótico. Leve derrame pleural derecho, de mayor cuantía que en estudio anterior asociado a engrosamiento pleural difuso. No se observa neumotórax. Reservorio de quimioterapia en pared torácica anterior izquierda con catéter con extremo en vena cava superior. Adenopatías retroperitoneales con centro hipodenso de hasta 27 mm y nódulo suprarrenal izquierdo de 12 mm, compatible con implante secundario.

Impresión diagnóstica:
Tromboembolismo pulmonar bilateral segmentario y subsegmentario de aspecto reciente sin signos de sobrecarga ventricular. Neoplasia pulmonar y linfangitis carcinomatosa a derecha con extensión hiliar y mediastínica, con marcada progresión del compromiso respecto a estudio previo. Leve derrame pleural derecho y engrosamiento pleural de mayor cuantía que en estudio anterior. Adenopatías mediastínicas e hiliares bilaterales de mayor tamaño.